Tomografía computada de tórax

Hallazgos:
Examen técnicamente suficiente, con opacificación de la arteria pulmonar y sus ramas principales. Contraste parcial de ramas de menor calibre y artefacto de movimiento que limita el estudio. Dudoso defecto de llene central que compromete las rama para el segmento basal lateral del LID. Cámaras cardíacas de tamaño adecuado, con relación VD/VI < a 1. Tronco de la arteria pulmonar mide 28 mm. Grandes vasos mediastínicos de trayecto y calibre normal. Placas de ateroma mixtas en aorta y troncos supraaórticos. Superficies pleurales y pericardio sin alteraciones. Adenopatías paratraqueal inferior derecha, retrotraqueal, subcarinal e hiliares derechas de hasta 13 mm. Vía aérea central permeable. Extensas condensaciones y opacidades parcheadas en vidrio esmerilado de distribución predominantemente periféricas que comprometen todos los segmentos pulmonares, en mayor medida, ambos lóbulos inferiores. Pequeño nódulo hipodenso tiroideo derecho de 6 mm. Pequeña hernia hiatal. No se observa lesiones óseas destructivas. Cambios degenerativos multisegmentarios mayor en columna cervical media. IMRESIÓN: Dudoso defecto de llene del segmento basal lateral del LID, que pudiese estar en contexto de tromboembolismo pulmonar segmentario. Sin signos de sobrecarga ventricular derecha. Hallazgos pulmonares altamente sugerentes de neumonía por COVID 19. Adenopatías mediastínicas e hiliares, de aspecto reactivo. Ateromatosis aórtica y de troncos supraaórticos. Pequeño nódulo tiroideo derecho.